Descripción de hallazgos: Árbol tráqueo-bronquial principal permeable. Pulmones sin imágenes de condensación. Nodulo subpleural triangular de 6 mm del segmento basal lateral del LII. Derrame pleural laminar bilateral. No se observa neumotórax. No se observa linfonodos mediastínicos aumentados de tamaño. Grandes vasos mediastínicos de trayecto y calibre normales. Corazón de tamaño normal. No se observa derrame pericárdico.
Impresión: Derrame pleural laminar bilateral. Nódulo de aspecto benigno del LII.